Informe de TC de tórax
Descripción de hallazgos: Vía aérea principal permeable. No se observa el nacimiento del lóbulo medio. La segmentación pulmonar derecha es similar a la izquierdo. No se observan focos de condensación ni nódulos sospechosos. Foco de atrapamiento aéreo en la base del pulmón derecho. No se observa derrame pleural ni pericárdico. Corazón de tamaño normal. Concordancia atrio ventricular y ventrículo arterial. Grandes vasos mediastínicos permeables, de calibre normal. El tronco de la arteria pulmonar mide 29 mm. Malformación pulmonar arteriovenosa, con arteria aferente única originada del tronco celíaco que se comunica con vena pulmonar derecha (única). Pequeña dilatación sacular veno de 4 mm de fondo y 3 mm de cuello en el segmento basal anterior (imagen 166, serie 3), sin signos de complicación. No se observan adenopatías. No se identifican lesiones óseas de aspecto agresivo. Colecistolitiasis. Quiste simple renal derecho de 27 mm. Cicatriz renal izquierda. Nefrolitiasis bilaterales de hasta 2 mm no obstructivas. Pequeña hernia hiatal.
Impresión: Malformación pulmonar arteriovenosa, con arteria aferente única originada del tronco celíaco y vena de drenaje pulmonar inferior derecha.